TC de tórax

Hallazgos:
Traquea y bronquios principales permeables y de calibre normal. Engrosamiento de paredes bronquiales en las regiones centrales de ambos pulmones en forma difusa. Enfisema centrolobulillar y paraseptal mayor en las regiones superiores. En el lóbulo inferior izquierdo se observa condensación que compromete principalmente los segmentos posterior y lateral de ubicación periférica. Mínima condensación subpleural basal posterior derecha. En el territorio vascular pulmonar no se observan defectos de llene que sugieran trombo embolismo. El tronco de la arteria pulmonar mide 2.9 cm a nivel de la bifurcación. La relación ventrículo derecho- ventrículo izquierdo es levemente mayor de 1, lo que sugiere sobrecarga en las cavidades derechas. Hígado de contorno y morfología irregular. Lee cantidad de líquido libre perihepático. Pequeños cálculos vesiculares calcificados.

Impresión:
No se observan hallazgos sugerentes de un tromboembolismo pulmonar. Enfisema pulmonar. Signos de sobrecarga de cavidades cardiacas derechas. Condensación en el lóbulo inferior izquierdo que puede corresponder a un foco neumónico. Signos de daño hepático crónico y colelitiasis.